Tomografía computada de tórax

Hallazgos:
Vía aérea principal permeable, secreciones en el lumen de la tráquea. Dilatación bronquial cilíndrica en lóbulo medio y lóbulos inferiores. Ascenso de la cúpula frénica derecha. Atelectasias segmentarias bibasales. No se observa focos de condensación ni nódulos pulmonares. Pequeño nódulo calcificado en el lóbulo tiroideo izquierdo. Derrame pleural leve bilateral. Pequeño engrosamiento pleural nodular en el segmento anterior del lóbulo superior derecho, de 3 mm de espesor. Grandes vasos mediastínicos de calibre normal. Calcificaciones parietales aórticas y en troncos supraaórticos. Corazón de tamaño normal. Extensas calcificaciones en arterias coronarias. Leve derrame pericárdico. No se observaron adenopatías mediastínicas. Adenopatías en las cadenas mamarias internas de hasta 7 mm.. Algunos linfonodos mediastínicos calcificados. Sin lesiones óseas de carácter agresivo. Extensa ascitis.

Impresión:
Leve derrame pleural bilateral y leve derrame pericárdico. Adenopatías en cadenas mamarias internas. Pequeño engrosamiento pleural nodular derecho, inespecífico. Atelectasias bibasales. Bronquiectasias bilaterales. Ateromatosis aortocoronaria. Extensa ascitis.